TC de tórax
Descripción de hallazgos: Árbol tráqueo-bronquial principal permeable. Grandes vasos mediastínicos de trayecto y calibre normal. Corazón de tamaño normal. Pequeños focos de condensación de distribución peribroncovascular en el lóbulo inferior izquierdo. En este lóbulo se observa además algunas areas de densidades reticulares intralobulillares con bronquiolectasias por tracción, compatibles con zonas de fibrosis. Enfisema centrolobulillar de predominio en segmentos superiores y quiste enfisematoso de 11 mm en segmento superior del LII. Dos nódulos calcificados en LSD, el mayor de 6 mm. No se observa derrame pleural. No se observa linfonodos mediastínicos aumentados de tamaño. Quiste renal bilateral, el mayor a derecha de 28 mm.
Impresión: Focos de condensación en el lóbulo inferior izquierdo de distribución peribroncovascular. Enfisema pulmonar centrolobulillar. Focos de fibrosis pulmonar en el lóbulo inferior izquierdo.